TC de tórax
Hallazgos: Árbol traqueo-bronquial principal permeable. Engrosamiento difuso de las paredes bronquiales, sin cambios. Enfermedad pulmonar intersticial bilateral con opacidades reticulares y bronquiectasias por tracción con gradiente ápico basal, de similar extensión. No se observa panalización ni imágenes de condensación. Han progresado levemente las tenues opacidades en vidrio esmerilado periférico en los segmentos posteriores de ambos pulmones, que puede estar en contexto de hipoventilación pulmonar. Atelectasias subsegmentarias en ambas bases pulmonares. Persiste el derrame pleural bilateral de predominio a derecha, de leve cuantía y similar magnitud. Pericardio sin alteraciones. Cardiomegalia a expensas principalmente de crecimiento de cavidades derechas. Cambios postquirúrgicos de revascularización miocárdica. Dispositivo marcapasos-desfibrilador en el hemitórax superior izquierdo, con electrodos sin cambios en posición. Grandes vasos mediastínicos de calibre normal. Ateromatosis aórtica y de troncos supraaórticos. Lesión hipodensa mediastínica paratraqueal derecha bien delimitada, de similar tamaño, sin cambios. Adenopatías paratraqueales inferiores izquierdas, subcarinales y linfonodo paraaórtico izquierdo de similar tamaño. Esqueleto torácico sin lesiones destructivas ni infiltrativas evidentes. Alambres de esternotomía continuos. Leve edema del tejido adiposo subcutáneo de la pared torácica.
Impresión diagnóstica: Signos enfermedad pulmonar intersticial difusa con elementos de fibrosis, con patrón de posible UIP, sin cambios. Tenues opacidades en vidrio esmerilado en ambas bases pulmonares, que pueden tener un origen hipoventilatorio. Leve derrame pleural bilateral, de similar magnitud. Adenopatías mediastínicas y lesión mediastínica paratraqueal derecha sin variaciones. Cardiomegalia. Ateromatosis aorta y cava y de troncos supraaórticos. Resto del examen sin cambios significativos.